Hallazgos:
Árbol traqueo-bronquial principal permeable. Pulmones sin imágenes de condensación ni nódulos sospechosos. Cambios cicatriciales y material de sutura en la periferia del pulmón derecho. Superficies pleurales y pericardio sin alteraciones. Corazón de tamaño normal. Grandes vasos mediastínicos de trayecto y calibre normales. No se observa linfonodos mediastínicos aumentados de tamaño. Esqueleto torácico sin lesiones traumáticas ni infiltrativas evidentes. Reservorio quimioterapia en región pectoral derecha con extremo distal de catéter en el lumen apical del ventrículo derecho.

Impresión:
Examen sin evidencia de diseminación secundaria.